TC de tórax
Descripción de hallazgos: Tubo de traqueostomía bien posicionado. Arbol traqueobronquial principal permeable. Persisten opacidades en vidrio esmerilado difusas bilaterales. Han aparecido focos de condensación peribroncovasculares bilaterales, en LM, LID, língula y LII, más confluente a este ultimo nivel. Significativa disminución del neumotórax derecho, siendo ahora de leve cuantía, con tubo de pleurostomía bien situado. Leve enfisema de partes blandas adyacente. Ha aparecido leve derrame pleural izquierdo, sin signos de loculación. Mediastino y corazón en línea media. No se observa signos inflamatorios ni gas. Ha aparecido leve derrame pericárdico. Adenopatía mediastínica infracarinal de 15 mm. Líneas venosas subclavias, la derecha en VCS y la izquierda insinuada en atrio derecho. Sonda enteral avanzada a abdomen. Resto del examen sin cambios significativos.
Impresión: Focos de condensación peribroncovascular y bibasales, de mayor tamaño en Língula y LII, asociado a vidrio esmerilado difuso bilateral, posiblemente en contexto inflamatorio-infeccioso. Adenopatía infracarinal. Leve neumotórax derecho. Leve derrame pleural izquierdo. Leve derrame pericárdico.